Tomografía computada de tórax
Antecedentes clínicos: Derrame pleural izquierdo en estudio, Obs fracturas vertebrales dorsales.
Hallazgos: Vía aérea principal permeable, con secreciones abundantes en bronquio fuente derecho. Engrosamiento difuso de las paredes bronquiales y leve dilatación bronquiolar basal derecha. Área focal de panalización en la periferia del segmento lateral del lóbulo medio. No se observa nódulos pulmonares de carácter sospechoso. Leve derrame pleural izquierdo, con densidad de agua, asociado atelectasia parcial del lóbulo inferior ipsilateral y de la língula, no se observa nódulos ni engrosamientos pleurales. Grandes vasos mediastínicos permeables. El tronco de la arteria pulmonar de calibre normal, sin embargo, las ramas están levemente dilatadas. Placas de ateroma parcialmente calcificadas parietales aórticas. Corazón con leve dilatación de cámaras derechas. Calcificaciones coronarias. No se observa derrame pericárdico. Nódulos hipodensos tiroideos izquierdos. No se observaron adenopatías. Acuñamiento del cuerpo vertebral T12. También hay leve disminución de altura de los cuerpos vertebrales de T7 a T9. Fusión parcial de cuerpos vertebrales cérvico-dorsales. Secuelas de fracturas del cuerpo del esternón, costales anteriores derechas y costales posteriores izquierdas. Lesión hepática hipodensa de 24 mm en el domo, de aspecto quístico y otra pequeña lesión también de aspecto quístico cortical renal derecha.
Impresión: Leve derrame pleural izquierdo. Leve dilatación de cámaras cardíacas derechas. Ateromatosis aortocoronaria. Nódulos tiroideos izquierdos. Secuelas de fracturas esternal y costales bilaterales. Fractura vertebral dorsal.